TC DE TÓRAX

HALLAZGOS:
Árbol traqueo bronquial principal permeable. Parénquima pulmonar muestra compromiso difuso caracterizado por opacidades de relleno alveolar de distribución centro lobulillar y predominio en lóbulos inferiores, asociadas a engrosamiento del intersticio peri bronco vascular, leve engrosamiento de septos inter lobulillares. Leve derrame pleural derecho. No observo neumotórax. Aorta y arteria pulmonar de calibre normal. Aorta torácica de calibre normal. Tronco de la arteria pulmonar aumento del calibre hasta 25 mm. Dispositivo de resincronizaciòn en pared torácica superior izquierda, electrodo a nivel de orejuela y ventrículo derechos, y seno coronario. Adenopatías paratraqueales superiores e inferiores. No observo derrame pericardico. Ginecomastia bilateral. En los cortes que incluyen abdomen se advierte ascitis peri hepática y peri esplénica e hígado de superficie algo irregular.

IMPRESIÓN:
Alteración pulmonar difusa, patrón sugerente de etiología infecciosa, considerar entre otras posibilidades neumonía viral. Cardiomegalia en el contexto de su enfermedad de base. Ascitis. Leve derrame pleural derecho.